Tomografía computada de tórax

Hallazgos:
Árbol traqueo-bronquial principal permeable. Pulmones adecuadamente insuflados, sin imágenes de condensación ni nódulos. El derrame pleural basal izquierdo ha desaparecido, persistiendo discreto engrosamiento del plano cisural. Corazón de tamaño normal. Grandes vasos mediastínicos de trayecto y calibre normales. Ateromatosis cálcica de aorta descendente. No se observan linfonodos mediastínicos aumentados de tamaño. Catéter de reservorio de quimioterapia con extremo distal en vena cava superior. Corazón de tamaño normal. Sutura metálica a nivel del esófago distal en relación a esófago-entero anastomosis. Esqueleto torácico sin lesiones.

Impresión:
Examen sin hallazgos patológicos.